TC de tórax
Hallazgos: Árbol traqueo-bronquial principal permeable. Pulmones bien insuflados, con presencia de bandas atelectásicas subsegmentarias a nivel del segmento lingular del lóbulo superior izquierdo, sin imágenes de condensación ni presencia de nódulos. Pequeños nódulos sólidos de 3 mm en el lóbulo superior izquierdo. Grandes vasos mediastínicos de trayecto y calibre normal. No se observa linfonodos mediastinicos mayores de 10 mm de diámetro. Corazón de tamaño normal. No se observa derrame pleural. Esqueleto torácico sin alteraciones.
Impresión: Pequeños nodulos pulmonares de naturaleza indeterminada.